TC DE TÓRAX

HALLAZGOS:
Traquea y bronquios principales permeables. No se observa imágenes de condensación. Enfisema paraseptal y centro lobulillar en lóbulos superiores. Nódulos pulmonares bilaterales, el mayor de 4 mm. en segmento anterior del lóbulo superior derecho, que no han variado significativamente de tamaño respecto a estudio previo. Nódulo calcificado paracisural inferior izquierdo y densidades irregulares del lóbulo inferior izquierdo de aspecto residual. No se observa derrame pleural ni neumotórax. Grandes vasos mediastínicos de trayecto y calibre normales. Corazón de tamaño normal. No se observa linfonodos mediastínicos ni hiliares mayores de 10 mm. Nódulos hipodensos tiroideos izquierdos. Calcificaciones pleurales izquierdas de aspecto residual.

IMPRESIÓN:
Nódulos pulmonares bilaterales estables en tamaño. Nódulos tiroideos izquierdos. Enfisema pulmonar.